TC DE TÓRAX
HALLAZGOS: Examen técnicamente adecuado, con buena opacificación de la arteria pulmonar y sus ramas. No se observa defectos de llene compatibles con trombos. Tronco de la arteria pulmonar de 28 mm de diámetro. Cámaras cardiacas de tamaño conservado, con relación VD/VI < 1. Grandes vasos mediastínicos sin alteraciones. No se observa adenopatías mediastínicas. Pequeña adenopatía hiliar izquierda de 9 mm, de aspecto reactivo. Superficies pleurales y pericardio sin alteraciones. Árbol traqueo-bronquial principal permeable. Tenues opacidades en vidrio esmerilado parcheadas predominantemente periféricas en lóbulos superiores, língula y lóbulos inferiores. No se observa nódulos sospechosos. Imagen quística aérea aislada de 8 mm en LID. Banda atelectásica basal izquierda. No se observa lesiones óseas destructivas.
IMPRESIÓN: Sin evidencia de tromboembolismo pulmonar. Hallazgos pulmonares concordantes con pequeños focos de neumonía por COVID-19 en evolución.